DESCRIPCIÓN DE HALLAZGOS:
Árbol tráqueo-bronquial principal permeable. Arquitectura pulmonar conservada. No se observa imágenes de condensación ni nódulos sospechosos. Superficie pleural y pericardio sin alteraciones. Grandes vasos mediastínicos de trayecto y calibre conservados. Corazón de tamaño normal. No se observa linfonodos mediastínicos aumentados de tamaño ni derrame pleural. Esqueleto torácico sin lesiones destructivas.

IMPRESIÓN DIAGNÓSTICA:
Examen sin hallazgos de significado patológico.